Informe de TC de tórax

Hallazgos:
Estudio no gatillado. Aorta torácica permeable y de calibre normal en todos sus segmentos. No se observa flap de disección, engrosamientos parietales ni hematoma intramural. Corazón de tamaño normal. Tronco arterial pulmonar de calibre normal. Orígenes de los troncos supraaórticos permeables y de configuración normal. No se observa adenopatías mediastínicas. Vía aérea principal permeable. No se observa foco de condensación ni nódulos sospechosos. Superficies pleurales lisas.No se observa derrame pleural. No se observa lesión traumática ni destructiva en el esqueleto torácico. Pequeña hernia hiatal por deslizamiento.

Impresión:
Angiotc de tórax sin hallazgos significativos. Pequeña hernia hiatal.